Tomografía computada de tórax

Descripción de hallazgos:
Pancitopenia, esplenomegalia en estudio, sospecha de linfoma. Hallazgos. Vía aérea principal permeable, con engrosamiento difuso de las paredes bronquiales. Extenso vidrio esmerilado bilateral de predominio peribroncovascular y distribución parcheada, mayor a derecha, asociado a engrosamiento septal y del intersticio axial y a nódulos pulmonares de distribución azarosa mal definidas de entre 2 y 10 mm. Pequeñas opacidades focales de relleno alveolar en los lóbulos inferiores. Derrame pleural laminar derecho. Grandes vasos mediastínicos permeables y de calibre normal. Corazón de tamaño normal. Líquido pericárdico laminar. Calcificaciones en arterias coronarias. Linfonodos mediastínicos paratraqueales inferiores bilaterales de hasta 13 mm en el eje menor e hiliares bilaterales de hasta 10 mm. Hepatoesplenomegalia. Aumento de tamaño difuso de la glándula tiroides, con un nódulo hipodenso derecha de 17 mm. Esqueleto torácico sin lesiones destructivas.

Impresión diagnóstica:
Compromiso pulmonar difuso según lo descrito que pudiera ser de origen inflamatorio - infeccioso. Derrame pleural laminar derecho. Adenopatías hiliares y mediastínicas. Ateromatosis coronaria. Bocio.